Informe de TC de tórax

Descripción de hallazgos:
Adecuada opacificación de arteria pulmonar y sus ramas. Arteria pulmonar mide 2.2 cm. Defecto de llene a nivel de la arteria para el segmento posterior del lóbulo inferior derecho. No observo otros defectos de llene. Relación VD/VI menor a 1. Corazón de tamaño normal. Tráquea y bronquios principales permeables. No se observan focos de condensación. No se observa derrame pleural ni neumotórax. Ocupación por densidad de partes blandas de vena yugular izquierda asociado a circulación colateral compatible con trombosis.

Impresión diagnóstica:
TEP segmentario basal derecho. Trombosis vena yugular interna izquierda.